Informe de TC de tórax

Hallazgos:
Examen técnicamente adecuado, con buena opacificación de la arteria pulmonar y sus ramas. Defecto de llene central en rama para el segmento anterior del lóbulo superior derecho de la arteria pulmonar y en las ramas subsegmentarias del segmento basal medial y posterior del lóbulo inferior derecho. Tronco de la arteria pulmonar de 31 mm de diámetro. Cámaras cardiacas de tamaño conservado, con relación VD/VI < 1. Pericardio sin alteraciones. Grandes vasos mediastínicos sin alteraciones. No se observan linfonodos mediastínicos aumentados de tamaño. Derrame pleural laminar izquierdo. Árbol traqueo-bronquial principal permeable. Divertículo traqueal postero lateral derecho de 30 mm de diámetro longitudinal. Múltiples focos de condensación de vidrio esmerilado parcheadas, de distribución peribroncovascular periférica, con algunas imágenes en halo reverso, que comprometen todos los lóbulos. Bandas subpleurales en segmentos basales de lóbulos inferiores y lóbulo medio. Secuelas de fractura costal en la cuarta, quinta y sexta costillas derechas y en la nueva sexta y séptima costillas izquierdas.

Impresión:
Tromboembolismo pulmonar segmentario y subsegmentario derecho. Leve dilatación del tronco de la arteria pulmonar. Hallazgos compatibles con patrón típico para neumonía por COVID 19.